TC DE TÓRAX

HALLAZGOS:
La arteria pulmonar y sus ramas presentan adecuada opacificación tras la administración de medio de contraste. No se identifica defectos de llenado endoluminales. El tronco de la arteria pulmonar mide 31 mm de diámetro. La relación ventrículo derecho - izquierdo es menor a 1. Aorta y grandes vasos permeables, con múltiples placas de ateroma calcificadas en su pared. Corazón aumentado de tamaño. No se identifica derrame pericárdico. Foco de condensación que compromete el segmento superior del lobulo inferior y el segmento posterior del lobulo superior derecho, con una excavación central. Engrosamiento del intersticio peribroncovascular en el lobulo inferior derecho. Derrame pleural leve a derecha.

IMPRESIÓN:
Examen negativo para TEP. Ateromatosis cálcica de la aorta. Foco de condensación en el área quirúrgica, sin variaciones significativas.